Tomografía computada de tórax

Hallazgos:
Examen técnicamente adecuado, con buena opacificación de la arteria pulmonar y sus ramas. Se identifican múltiples defectos de llenado hipodensos centrales en ramas para todos los segmentos del lóbulo superior derecho, en rama lobar inferior derecha, con extensión a ramas segmentarias, en rama para el segmento anterior de lóbulo superior izquierdo, y en ramas segmentarias para los segmentos basal posterior y lateral del lóbulo inferior izquierdo. Todos son compatibles con trombos agudos. El tronco de la arteria pulmonar mide 27 mm. Cámaras cardíacas de tamaño conservado, con relación VD/VI <1. No se observa derrame pericárdico. Restantes grandes vasos mediastínicos de trayecto y calibre habitual. No se observa linfonodos mediastínicos aumentados de tamaño. Árbol traqueobronquial principal permeable. Foco de condensación periférico de morfología triangular en el segmento superior del lóbulo inferior derecho, sugerente de infarto pulmonar. No se observa derrame pleural. Estructura ósea sin lesiones de aspecto agresivo.

Impresión diagnóstica:
Tromboembolismo pulmonar agudo bilateral lobar y segmentario, sin signos de sobrecarga de cavidades derechas. Foco de condensación en el lóbulo inferior derecho, sugerente de infarto pulmonar.